Informe de TC de tórax
Hallazgos: Tráquea y bronquios principales permeables. Moderada dilatación del tronco de la arteria pulmonar (34 mm). Aorta de trayecto y calibre normales. Corazón de tamaño normal. No se observa derrame pericárdico. Finas bandas atelectásicas en ambos lóbulos inferiores, algunas con broncograma aéreo. También se observa algunas opacidades aisladas con patrón peri lobulillar. No se observa derrame pleural. Marcada disminución de los coefiientes de atenuación del hígado, compatible con esteatosis.
Impresión: Las bandas atelectásicas con broncograma aéreo pueden corresponder a manifestación atípica de neumonía organizada (o secuela de ella), acorde con el compromiso pulmonar asociado al diagnóstico clínico. Dilatación de la arteria pulmonar lo que puede corresponder a manifestación de hipertensión pulmonar.